Tomografía computada de tórax
Hallazgos: Árbol traqueo-bronquial principal permeable. Pulmones adecuadamente insuflados, sin imágenes de condensación. Nódulo sólido de 11 mm, en segmento apical del LSD, paratraqueal que ha aumentado de tamaño al comparar con examen anterior . Existen otros pequeños nódulos menores de 3 mm bilaterales, estables. Superficies pleurales y pericardio sin alteraciones. Corazón de tamaño normal. Grandes vasos mediastínicos de trayecto y calibre normales. Leve ateromatosis calcificada de aorta torácica y arterias coronarias. Calcificación del anillo valvular aórtico. Linfonodos subaórticos de hasta 7 mm. Linnfonodos axilares bilaterales, de hasta 11 mm, calcificados a izqueirda. Esqueleto torácico sin lesiones traumáticas ni infiltrativas evidentes. Foco de enostosis en cuerpo de D7, sin cambios.
Impresión diagnóstica: Nódulo pulmonar en segmento apical del LSD, de aspecto sospechoso. Pequeños nódulos pulmonares, estables. Ateromatosis cálcica aorto-coronaria.